TC de tórax
Hallazgos: Árbol traqueobronquial principal permeable. No se identifican focos de condensación ni nódulos sospechosos. Pequeñas bandas atelectásicas del lóbulo medio y basal izquierda. No se identifica derrame pleural ni pericárdico. Corazón de tamaño normal. Cámaras cardíacas con relación VD/VI menor a 1. Grandes vasos mediastínicos de calibre y trayecto conservados. Tronco de la arteria pulmonar de calibre normal, mide 26 mm. Adenopatía mediastínica paratraqueal inferior izquierda de 10 mm. No se observan otros linfonodos mediastínicos mayores de 10mm. Esqueleto torácico sin lesiones de aspecto agresivo. Aumento densidad en el arco anterior de la tercera costilla, inespecífico. Incidentalmente se observa un defecto de llene central en la arteria para el segmento posterior del lóbulo inferior izquierdo que
Impresión: Reservorio de quimioterapia en región pectoral izquierda, con extremo distal del catéter en vena cava superior. impresión: Pequeño defecto de llene en arteria segmentaria del lóbulo inferior izquierdo sugerente de tromboembolismo pulmonar. Adenopatía mediastínica paratraqueal inferior izquierda.